TC de tórax
Hallazgos: Árbol traqueo-bronquial principal permeable. Varias imágenes de impactación mucosa bronquial en lóbulos inferiores. Grandes vasos mediastínicos sin alteraciones, salvo calcificación leve del arco aortico. Pulmones adecuadamente insuflados. Atelectasia cicatricial en el LSI y LID. Focos de condensación en los segmentos posterior del LSD y superior y basal posterior del LID. Enfisema centrolobulillar y parasepatal, de carácter leve. Superficies pleurales y pericardio sin alteraciones. Linfonodos aumentados de tamaño en la región yugular baja derecha. Corazón de tamaño normal Esqueleto torácico sin lesiones. Incidentalmente se observa nódulo hipodenso tiroideo derecho de 14mm.
Impresión diagnóstica: Múltiples atelectasias cicatrizales pulmonares y alteración de la vía aérea, puede corresponder a secuelas de enfermedad granulomatosa. Leve enfisema centrolobulillar y paraseptal bilateral. Focos de condensación pulmonar en los segmentos descritos.